INFORME DE TC DE TÓRAX

HALLAZGOS:
Árbol traqueo-bronquial principal permeable. Engrosamiento de las paredes bronquiales. No se observa focos de condensación. Los pequeños nódulos sólidos pulmonares derechos no han presentado cambios significativos respecto a estudios previos (p.ej. imagen 96). No han aparecido nuevos nódulos. Enfisema paraseptal, centrolobulillar y bulas subpleurales apicales derechas, sin variaciones significativas. No se observa derrame pleural. Tenue patrón de atenuación en mosaico pulmonar bilateral, más evidente a izquierda, puede reflejar bronquiolitis constrictiva. Corazón de tamaño normal. Superficie pericárdica sin alteraciones. Stent coronario derecho. Discreta dilatación de la raíz aórtica, región sinusal mide 40 mm. No se observan linfonodos mediastínicos mayores de 10 mm. En el esqueleto torácico no se observan lesiones óseas traumáticas ni destructivas. Cambios degenerativos en la columna dorsal. Reservorio de quimioterapia pectoral derecho con extremo distal del catéter en vena cava superior. Pequeño nódulo tiroideo izquierdo sin cambios.

IMPRESIÓN DIAGNÓSTICA:
Estabilidad de los nódulos pulmonares derechos respecto a estudios previos. Resto del estudio sin cambios.